Descripción de hallazgos:
Árbol traqueo-bronquial principal permeable. Tenues opacidades perihiliares y peribroncovasculares en vidrio esmerilado. Algunas opacidades reticulares bilaterales en áreas dependientes. Nódulo de 4 mm en el segmento superior del lóbulo inferior derecho, calcificado (imagen 217). Atelectasias subsegmentarias en lóbulo medio, língula y lóbulos inferiores. No se observa derrame pleural. Corazón de tamaño normal. Superficie pericárdica sin alteraciones. Grandes vasos mediastínicos de trayecto y calibre conservados. No se observan linfonodos mediastínicos ni axilares aumentados de tamaño. En el esqueleto torácico no se observan lesiones óseas destructivas.

Impresión:
Tenues opacidades en vidrio esmerilado perihiliares peribroncovasculares bilaterales, de apariencia indeterminada, con hallazgos inespecíficos para neumonía COVID 19. Se debe incluir este y otros diagnósticos diferenciales. Atelectasias subsegmentarias bilaterales.